TC DE TÓRAX

DESCRIPCIÓN DE HALLAZGOS:
Árbol traqueo bronquial principal permeable. En el parénquima pulmonar ha aumentado significativamente de tamaño los nódulos pulmonares, visibles en estudio previo, y han aparecido numerosos nódulos adicionales, a modo de ejemplo, los de mayor tamaño corresponden a una masa de 5.7 cm ubicada en el segmento posterior del lóbulo posterior del lóbulo superior derecho en su región central, uno de 4.2 cm ubicado en el segmento basal medial del lóbulo inferior derecho y uno de 3.1 cm ubicado en este mismo segmento. Ocupación por material hipodenso de la vena pulmonar inferior derecha, material que se insinúa levemente a la aurícula izquierda. Hay aumento difuso de la densidad del lóbulo inferior derecho en relación con el área de drenaje de la vena recién descrita, observando un área hipodensa del parénquima pulmonar hacia el seno costofrénico derecho, con una cavitación irregular en su interior. Derrame pleural derecho de leve cuantía. En el mediastino no observo adenopatías. La aorta y arteria pulmonar son de calibre normal. Corazón de tamaño normal. No observo derrame pericárdico. Reservorio de quimioterapia en pared torácica superior derecha, extremo distal de catéter a nivel del tronco venoso derecho.

IMPRESIÓN:
Aumento de tamaño y número de los nódulos pulmonares. Signos de invasión de la vena pulmonar inferior derecha, asociado a una imagen de probable infarto.